TC de tórax

Descripción de hallazgos:
Arbol tráqueo bronquial principal permeable. No se observan imágenes de condensación ni nódulos mayores de 4 mm. No se observa derrame pleural ni neumotórax. Grandes vasos mediastínicos de trayecto y calibre normal. No se observan adenopatías mediastínicas. Linfonodos mediastínicos superiores de leve menor tamaño que en estudio anterior. Han disminuido de tamaño adenopatía adyacente a la aorta en el tercio medio y otra en la región distal en relación al hiato del esófago. Medían 16 y 25 mm y miden 11 y 20 mm aprox. Silueta cardíaca de tamaño normal.

Impresión:
Disminución de tamaño de adenopatias mediastínicas posteriores.